TC DE TÓRAX

HALLAZGOS:
Adecuada opacificación de la arteria pulmonar, sus ramas principales y segmentarias. No se aprecian defectos de lleno que sugieran trombos. Tronco de la arteria pulmonar de calibre conservado. Restantes grandes vasos del mediastino de calibre y trayecto normales. Corazón de tamaño normal. Relación VD / VI menor a 1. Vía aérea principal permeable. Pulmones sin focos de condensación. Nódulo sólido, subpleural y poligonal, de 5 mm en el segmento medial del lóbulo medio, con aspecto de linfonodo intrapulmonar. (imagen 189). otro nódulo de similares características, adyacente la cisura menor, de 7 mm (imagen 138). Otro nódulo de 5 mm en el segmento lateral del lóbulo medio, con aspecto de impactación mucosa (imagen 173). Nódulo pleural derecho, adyacente al lóbulo superior, con densidad partes blandas, de bordes lisos, de 25 mm. No se observa derrame pleural ni pericárdico. Linfonodos mediastínicos de tamaño normal.

IMPRESIÓN DIAGNÓSTICA:
Examen sin evidencias de tromboembolismo pulmonar. Nódulos sólidos pulmonares con aspecto de linfonodos intrapulmonares en el lóbulo medio. Nódulo sólido pleural derecho, posiblemente un tumor fibroso.